Informe de TC de tórax

Descripción de hallazgos:
Árbol tráqueo-bronquial principal permeable. Grandes vasos mediastínicos de trayecto y calibre normal. Ateromatosis cálcica aortica. Pulmones bien insuflados. Presenta atelectasias bibasales y en lóbulo superior izquierdo sugerente de proceso cicatricial. No se observa derrame pleural. No se observa linfonodos mediastínicos aumentados de tamaño. Corazón de tamaño normal. Fractura de arco anterior de primera y segunda costilla a derecha. Fractura de tercera a séptima costilla izquierda. Cuerpos vertebrales sin signos de fractura.

Impresión:
Múltiples fracturas costales bilaterales según lo descrito. Ateromatosis cálcica del arco aortico.